Hallazgos:
Vía aérea principal permeable. Nódulo sólido de 5 mm en el segmento basal posterior del LID (imagen 142). Nódulo sólido adosado a la superficie pleural en el segmento lingular inferior (imagen 141), posiblemente linfonodo intrapulmonar. No se observa derrame pleural. Superficies pleurales lisas. Grandes vasos mediastínicos de calibre conservado. Corazón de tamaño normal. Linfonodos mediastínicos de tamaño normal. Esqueleto torácico sin lesiones sustitutivas. Placas de ateroma hipodensas en aorta descendente.

Impresión diagnóstica:
Pequeños nódulos pulmonares de naturaleza indeterminada.